TC DE TÓRAX

HALLAZGOS:
Examen limitado por artefacto de movimiento respiratorio y cardiaco. Se logra adecuado contraste a nivel de arteria pulmonar y ramas segmentarias. No se observan defectos de llene sugerentes de trombos. Arteria pulmonar a nivel de la bifurcación de calibre normal, mide 28 mm. Aumento de tamaño de ventrículo derecho, mide hasta 42 mm en cuatro cámaras, con rectificación del septo interventricular y con relación VD/VI mayor a 1. No se observa engrosamiento de la pared del ventrículo derecho. Restantes vasos mediastínicos de trayecto y calibre normal. No se observa derrame pleural. Adenopatías mediastínicas e hiliares bilaterales, de hasta 16 mm en la región subcarinal. Árbol tráqueo-bronquial principal permeable. Pulmones disminuidos de volumen, especialmente de los lóbulos inferiores. Marcado aumento del compromiso fibrótico pulmonar bilateral, especialmente de las bronquiectasias y bronquiolectasias por tracción, que se asocian a opacidades reticulares de predominio periférico y zonas de vidrio esmerilado, que presentan gradiente craneocaudal. No se observa panalización. Lóbulo tiroideo izquierdo no visualizado. Esqueleto toráxico sin lesiones traumáticas ni sustitutivas.

IMPRESIÓN:
Examen sin evidencias de tromboembolismo pulmonar. Signos de sobrecarga ventricular derecha. Enfermedad pulmonar difusa con fibrosis, con mayor compromiso que en estudio previo. Adenopatías mediastínicas e hiliares.